Tomografía computada de tórax

Antecedentes clínicos:
CA de colon operado. Quimioterapia. No se cuenta con exámenes previos para comparar.

Descripción de hallazgos:
Tráquea y bronquios permeables, de calibre conservado. Parénquima pulmonar sin focos de condensación ni nódulos sospechosos. No se observa derrame pleural. Grandes vasos del mediastino de trayecto y calibre conservado. Corazón de tamaño normal. No se observan linfonodos hiliares o mediastínicos aumentados de tamaño. No se observan adenopatías cervicales o axilares. Disminución de altura del aspecto posterior del cuerpo vertebral de D4, sin imagen de partes blandas asociado.

Impresión:
Examen sin hallazgos sugerentes de diseminación secundaria,